TC DE TÓRAX

HALLAZGOS:
No ha variado la imagen de válvula bien posicionada en situación aórtica, sin colecciones perivalvulares y con una calcificación profunda hacia anterior en la fibrosa mitroaórtica sin variación. Origen de arterias coronarias de aspecto normal. Hay una imagen de recambio de la aorta ascendente por una prótesis que muestra paredes densas, en relación a la cual persiste un defecto neto adosado a la pared, sin elementos móviles y cuya morfología y tamaño no han variado al comparar con estudios previos. No se observa otras alteraciones parietales. Arco aórtico de calibre normal con ateroma leve. Troncos supraaórticos permeables. Aorta descendente de calibre normal sin alteraciones parietales significativas. Corazón de tamaño conservado. No hay derrame pleural ni pericárdico. La tráquea y los bronquios principales se ven permeables. Pulmones expandidos con mínima alteración intersticial de distribución periférica sin variación. Las imágenes de abdomen superior no muestran alteraciones significativas.

IMPRESIÓN:
Control de trombo periférico organizado en la prótesis de la aorta ascendente, sin variación.